TC DE TÓRAX

DESCRIPCIÓN DE HALLAZGOS:
Árbol tráqueo-bronquial principal permeable. Grandes vasos mediastínicos de trayecto y calibre normal. En aorta se observan placas calcicas parietales marginales. Pulmones bien insuflados, sin sombras de condensación ni nódulos. No se observa derrame pleural. Dos linfonodos aumentados de tamaño en el mediastino posterior de hasta 12 mm Corazón de tamaño aumentado. Cambios degenerativos en columna dorsal caracterizada por disminución de espacios intervertebrales y osteofitos en cara anterior de cuerpos vertebrales, asociado a cambios fibróticos en parénquima pulmonar adyacente en margen medial de lóbulo inferior derecho.

IMPRESIÓN DIAGNÓSTICA:
Cambios degenerativos en columna dorsal, asociado a fibrosis de parénquima pulmonar adyacente. Adenopatías aisladas en el mediastino posterior Ateromatosis aórtica.